Informe de TC de tórax
Descripción de hallazgos: Tráquea y bronquios principales permeables. Leve dilatación cilíndrica de bronquios segmentarios y distales de predominio en lóbulos inferiores. Atelectasia subsegmentaria basal bilateral. Nódulo pulmonar sólido alargado en el lóbulo inferior derecho de 6 mm (imagen 173). La aorta torácica presenta una dilatación sacular focal en la cara lateral izquierda del arco, de una profundidad de 15 mm, asociada a engrosamiento parietal. Ateroma con placas parcialmente calcificadas del arco, y segmento descendente, de superficie lisa. Troncos supraaórticos permeables, tortuosos. Corazón aumentado de tamaño, dilatación de cavidades derechas. No hay derrame pleural ni pericárdico. Incidentalmente se observa aumento de tamaño de la glándula tiroides. No observo lesión ósea destructiva, hay cambios degenerativos de la columna dorsal.
Impresión: Dilatación focal sacular del arco aórtico plantea diagnóstico diferencial entre seudoaneurisma versus úlcera penetrante, correlacionar con cuadro clínico y eventualmente controlar con angio tomografía. Nódulo pulmonar de naturaleza indeterminada. Bronquiectasias de predominio basal.